Hallazgos:
Vía aérea principal permeable. No se observa focos de condensación ni nódulos pulmonares mayores de 4 mm. Bandas parenquimatosas de aspecto residual en el segmento posterior del lóbulo superior derecho. No se observa derrame pleural. Superficie pleural lisa. Grandes vasos mediastínicos permeables y de calibre normal. Corazón de tamaño normal. No se observa derrame pericárdico. Linfonodos mediastínicos, hiliares ni axilares de tamaño normal. Esqueleto torácico sin lesiones destructivas.

Impresión:
Sin evidencias de diseminación secundaria torácica.